TC DE TÓRAX
HALLAZGOS: Vía aérea principal permeable. Bronquiectasias cilíndricas aisladas en el segmento medial del lóbulo medio. No se observa focos de condensación. Tenue opacidad en vidrio esmerilado peribroncovascular en el segmento basal posterior del lóbulo inferior derecho. Nódulo subsólido de 8 mm en el segmento posterior del lóbulo superior derecho, con pequeño componente sólido de 4 mm (imagen 92). No se observa derrame pleural, superficie pleural lisa. Grandes vasos mediastínicos de calibre normal. Calcificaciones aórticas. Corazón de tamaño conservado. Extensas calcificaciones en arterias coronarias. No se observa derrame pericárdico. Pequeña hernia hiatal por deslizamiento. No se observa adenopatías. Esqueleto torácico sin lesiones infiltrativas. Acentuados cambios degenerativos en columna vertebral.
IMPRESIÓN: Nódulo subsólido del lóbulo superior derecho, de naturaleza indeterminada. Se sugiere controlar en tres a seis meses. Tenue foco de vidrio esmerilado del lóbulo inferior derecho, de aspecto inflamatorio. Ateromatosis aortocoronaria. Hernia hiatal.